Tomografía computada de tórax

Descripción de hallazgos:
Árbol tráqueo-bronquial principal permeable. Tubo traqueal bien posicionado. Opacidades parcheadas, nodulares y en vidrio esmerilado de predominio en ambos lóbulos superiores, mayor a izquierda. Grandes vasos mediastínicos de trayecto y calibre normal. Calcificaciones aórticas y coronarias. Cambios postquirúrgicos de cirugía de revascularización. Leve derrame pleural bilateral asociado a condensación con disminución de volumen y broncograma aéreo en segmentos basales posteriores y laterales. No se observa linfonodos mediastínicos aumentados de tamaño. Corazón aumentado de tamaño. Sonda enteral con extremo en duodeno.

Impresión diagnóstica:
Los hallazgos descritos en parénquima pulmonar son compatibles con compromiso infeccioso. Correlacionar con antecedentes clínicos. Derrame pleural leve bilateral. Cardiomegalia, cardiopatia coronaria operada.